Informe de TC de tórax
Descripción de hallazgos: Vía aérea central permeable. Traqueocele de 9 mm con algunas pequeñas lobulaciones y pequeño broncocele izquierdo. Múltiples bronquiectasias varicosas y saculares de predominio en lóbulo medio y ambos lóbulos inferiores, mayores a izquierda, con algunos tapones mucosos en su interior, que determinan atelectasias del lóbulo inferior izquierdo y del lóbulo medio y áreas de mosaico de perfusión en lóbulo medio y ambos lóbulos inferiores. Corazón de tamaño normal. Pericardio y superficies pleurales sin alteraciones. No se observan linfonodos mediastínicos mayores de 10 mm. Arterias bronquiales dilatadas hasta 4 mm. Grandes vasos mediastínicos de calibre y trayecto conservado. La aorta ascendente mide 23 mm y la descendente mide 29 mm. El tronco de la arteria pulmonar mide 23 mm. No se observan adenopatías mediastínicos mayores de 10 mm. Esqueleto torácico sin alteraciones.
Impresión diagnóstica: Múltiples bronquiectasias saculares y varicosas bilaterales que determinan atelectasias en lóbulo inferior izquierdo y lóbulo medio asociadas a áreas de mosaico de perfusión posiblemente post infecciosas. Dilatación de arterias bronquiales.